TOMOGRAFÍA COMPUTADA DE TÓRAX

HALLAZGOS:
Árbol traqueo-bronquial principal permeable. Leve engrosamiento bronquial y bronquiolectasias cilíndricas en lóbulo medio y língula con impactaciones mucosas, sin mayores cambios. No se observa focos de condensación ni derrame pleural. Los nódulos en vidrio esmerilado del segmento apical del LSD (imagen 45) y segmento basal anterior del LID (imagen 204), no presentan cambios significativos. Atelectasia cicatricial parcial del segmento superior del LII. Trazas de enfisema centrolobulillar en el LII, sin cambios. Grandes vasos mediastínicos permeables, secuelas de trombosis de vena yugular interna derecha. Ateromatosis parcialmente calcificada de la aorta y calcificaciones en arteria coronarias. Corazón de tamaño normal, pericardio sin alteraciones. No se observa adenopatías mediastínicas, hiliares ni axilares. Calcificaciones mamarias derechas y clips en ambas mamas. Reservorio de quimioterapia en hemitórax derecho con extremo distal en vena cava superior. Esqueleto torácico sin lesiones óseas de aspecto agresivo. Espondilosis dorsal. Nódulos hipodensos tiroideos bilaterales, de similar tamaño al del estudio previo. Pequeña hernia hiatal por deslizamiento. Hernias diafragmáticas posteriores con contenido adiposo.

IMPRESIÓN:
Pequeños nódulos pulmonares subsólidos, estables. Resto del estudio sin cambios significativos.